Tomografía computada de tórax
Hallazgos: El árbol traqueobronquial principal se observa permeable. Lobectomía inferior derecha. Pequeños nódulos pulmonares bilaterales sin variaciones con respecto a tomografía previa. En ambos pulmones se observa un patrón de atenuación en mosaico en perfusión posiblemente por patología de la vía aérea pequeña. El tronco y la arteria pulmonar se observa de calibre normal. No se observa linfonodos mediastínicos aumentados de tamaño. Cámaras cardiacas de tamaño normal. Hernia hiatal.